Hallazgos:
Árbol traqueo-bronquial principal permeable. No se identifican focos de condensación ni nódulos. Superficies pleurales y pericardio sin alteraciones. Corazón de tamaño normal. Grandes vasos mediastínicos de calibre y trayecto conservados. No identifico linfonodos mediastínicos aumentados de tamaño. Esqueleto torácico sin lesiones óseas traumáticas ni destructivas evidentes. Cambios quirúrgicos en la región supra escapular derecha. No se observan lesiones expansivas a este nivel.

Impresión:
Estudio sin evidencia de metástasis o recidiva de primario conocido.